Tomografía computada de tórax
Hallazgos: Vía aérea principal permeable. No se observan focos de condensación ni nódulos de carácter sospechoso. Superficies pleurales y pericardio sin alteraciones. Corazón de tamaño normal. Grandes vasos mediastínicos de trayecto y calibre normales. No se observa linfonodos mediastínicos aumentados de tamaño. Esqueleto torácico sin lesiones destructivas evidentes.
Impresión: Examen sin evidencia de diseminación en el tórax de primario conocido.